Tomografía computada de tórax

Descripción de hallazgos:
Árbol tráqueo-bronquial principal permeable. Engrosamiento bronquial bilateral. Grandes vasos mediastínicos de trayecto y calibre normal. Pulmones bien insuflados, sin imágenes de condensación ni nódulos. No se observa derrame pleural. No se observa linfonodos mediastínicos aumentados de tamaño. Corazón de tamaño normal. Nódulo tiroideo izquierdo de 10 mm y nódulo derecho calcificado en su periferia.

Impresión:
Signos inflamatorios bronquiales. Nódulos tiroideos.